Descripción de hallazgos: Adecuado contraste arteria pulmonar y ramas principales. No se observa defectos de llene sugerentes de trombos. Tronco de la arteria pulmonar de calibre normal. Cámaras cardíacas de tamaño normal, con una relación VD - VI menor de 1. Calcificaciones en plano valvular aórtico y arterias coronarias. No se observa derrame pericárdico. Aorta torácica de calibre normal. Linfonodos mediastínicos de tamaño normal. Sonda enteral con extremo distal en esófago distal, el que se encuentra dilatado con abundante contenido heterogéneo. Vía aérea principal permeable, con algunas secreciones en tráquea y bronquio fuente derecho y ocupación completa del bronquio del lóbulo inferior derecho por contenido hipodenso. Atelectasia completa del lóbulo inferior izquierdo y de gran parte del lóbulo inferior derecho. Algunos nódulos pulmonares derechos de hasta 4 mm. Derrame pleural izquierdo leve. Nódulo subcutáneo con densidad líquido a nivel paraesternal izquierdo de 19 mm, sin cambios significativos. Esqueleto torácico sin lesiones destructivas. Glándula tiroides aumentada de tamaño, heterogénea, con algunos pequeños nódulos hipodensos.
Impresión: Sin evidencias de tromboembolía pulmonar. Atelectasia de lóbulos inferiores, con oclusión bronquial por secreciones en el lóbulo inferior derecho. Derrame pleural izquierdo. Ateromatosis coronaria. Pequeños nódulos pulmonares derechos de naturaleza indeterminada.